Hallazgos: Árbol tráqueo-bronquial principal permeable. Campos pulmonares sin imágenes de condensación. Pequeño nódulo de 3 mm en el lóbulo inferior derecho, sin cambios con respecto a examenes previos. Grandes vasos mediastínicos de trayecto y calibre normal. Placas de ateroma calcificadas aórtica y coronaria. No se observa derrame pleural. No se observa linfonodos mediastínicos aumentados de tamaño. Corazón de tamaño normal. Nódulo tiroideo izquierdo de 23 mm. Sin cambios respecto a estudio previo. Esqueleto torácico sin lesiones traumáticas o infiltrativas evidentes.
Impresión: Pequeño nódulo pulmonar derecho benigno (estable en más de dos años). Nódulo tiroideo izquierdo sin variaciones respecto a estudio previo. Aterosclerosis aórtica y coronaria.